Informe de TC de tórax

Hallazgos:
Árbol tráqueo-bronquial principal permeable. Grandes vasos mediastínicos de trayecto normal. Leve dilatación del tronco de la arteria pulmonar, mide 31 mm en el eje mayor. Arterioesclerosis cálcica aórtica y coronaria. Pulmones bien insuflados, sin imágenes de condensación. Atelectasias subsegmentarias basales posteriores. Numerosos nódulos pulmonares bilaterales (al menos 10), con tamaño que varían entre 2 y 7 mm, los mayores ubicados en el segmento lateral y posterior del LID. No se observa derrame pleural. No se observa linfonodos mediastínicos aumentados de tamaño. Corazón de tamaño normal. Gran Hernia hiatal. Nódulos tiroídeos, el mayor de 14 mm en el lóbulo izquierdo. Formación hipodensa a nivel de la cabeza humeral derecha de 8 cms aprox, asociado a cambios degenerativos glenohumerales.

Impresión:
Nódulos pulmonares bilaterales que pueden corresponder a diseminación de enfermedad de base. Leve dilatación del tronco de la arteria pulmonar, que puede corresponder a hipertensión pulmonar. Gran Hernia hiatal. Nódulos tiroídeos. Formación hipodensa a nivel de la cabeza humeral derecha asociado a cambios degenerativos glenohumerales, que puede corresponder a una bursitis. Se sugiere evaluar dirigidamente.